Antecedentes: Dolor abdominal. Tabaquismo.
Hallazgos: Pulmones hipoinsuflados con la pared posterior no cartilaginosa de la tráquea plana. Vía aérea principal permeable. Leve engrosamiento de paredes bronquiales bilaterales. No se observan imágenes de condensación. Opacidades de Vidrio esmerilado difuso bilateral que podría estar dado por la hipoinsuflación. No se observan nódulos pulmonares mayores 5 mm de diámetro. Superficies pleurales sin alteraciones. Pericardio fino. Corazón de tamaño normal. Leve ateromatosis aórtica y calcificaciones en el cayado de la ácigos. Grandes vasos mediastínicos de calibre y trayecto normal. El tronco de la arteria pulmonar mide 22 mm de diámetro. No se observan linfonodos mediastínicos aumentados de tamaño. Esqueleto torácico sin lesiones óseas traumáticas ni destructivas.
Impresión diagnóstica: Leve ateromatosis aórtica. Leve engrosamiento de las paredes bronquiales que puede estar dado por tabaquismo.